TC de tórax

Hallazgos:
Vía aérea principal permeable. No se observa imágenes de condensación. Enfisema centrolobulillar, de predominio en lóbulos superiores. Nódulos pulmonares poligonales subpleurales (5), de hasta 4 mm con aspecto de linfonodos intrapulmonares. No se observa derrame pleural ni neumotórax. Grandes vasos mediastínicos de trayecto y calibre conservados. Corazón levemente aumentado de tamaño. No se observa linfonodos mediastínicos aumentados de tamaño.

Impresión:
Leve cardiomegalia. Nódulos pulmonares subpleurales, de naturaleza indeterminada, con aspecto de linfonodos intrapulmonares. Enfisema leve.